TC de tórax
Descripción de hallazgos: Árbol tráqueo-bronquial principal permeable. Grandes vasos mediastínicos de trayecto y calibre normal. Pulmones bien insuflados, sin sombras de condensación. Nódulos subpleurales en segmento posterior del LSD de 4mm, segmento basal anterior de LID de 5mm y lingular de 5mm. Dos nódulos pulmonares de 4mm en segmento basal lateral del LID. Todos han disminuido de tamaño con respecto a control previo. No se observa derrame pleural. No se observa linfonodos mediastínicos aumentados de tamaño. Corazón de tamaño normal.
Impresión diagnóstica: Nódulos pulmonares de naturaleza indeterminada, de menor tamaño con respecto a control previo.